Informe de TC de tórax

Descripción de hallazgos:
Pulmones adecuadamente insuflados. Masa pulmonar basal derecha de aproximadamente 88 mm de diámetro mayor, que determina compresión de los bronquios subsegmentarios para el basal lateral, posterior y medial. El resto del árbol traqueo-bronquial principal se encuentra permeable, con algunas secreciones en su lumen. Áreas de panalización de predominio subpleural con gradiente apicobasal asociado a la presencia de bronquiectasias por tracción principalmente hacia las bases. No se observan focos de condensación. No se observan nódulos mayores de 5 mm. No se observa engrosamiento ni derrame pleural. Tampoco hay evidencia de neumotórax. Corazón de tamaño normal. No se observa engrosamiento ni derrame pericárdico. Grandes vasos mediastínicos de trayecto y calibre normales. Ateromatosis calcificada aórtica. No se identifican linfonodos hiliares ni mediastínicas aumentadas de tamaño. Marcapasos pectoral izquierdo, con electrodo ubicado en ventrículo derecho. Esqueleto torácico sin evidencia lesión ósea traumática destructiva. Cambios degenerativos de la columna cervical y dorsolumbar.

Impresión diagnóstica:
Masa pulmonar basal derecha de aspecto neoplásico. Para una mejor caracterización se sugiere estudiar de forma diferida con TC con contraste. Enfermedad pulmonar intersticial difusa fibrótica, consistente con patrón UIP.